Tomografía computada de tórax

Hallazgos:
Árbol traqueo bronquial permeable, con pequeño acúmulo de secreciones supracarinal (desaparece posterior a maniobras de tos). Parénquima pulmonar sin imágenes de condensación. Escasas imágenes de fibrosis periosteofitos en el segmento basal posterior del lóbulo inferior derecho. Pequeña opacidad focal en vidrio esmerilado de 8 mm en el segmento basal medial del lóbulo inferior derecho. Grandes vasos mediastínicos de calibre y trayecto normales. No se observan linfonodos aumentados de tamaño. Corazón de tamaño normal. Superficies pleurales y pericárdica sin alteraciones. No se observa derrame pleural. Esqueleto óseo sin lesiones.

Impresión:
Opacidad focal en vidrio esmerilado en el lóbulo inferior derecho. Se sugiere controlar.